TOMOGRAFÍA COMPUTADA DE TÓRAX

HALLAZGOS:
Vía aérea principal permeable. Cambios de aspecto postquirúrgico en el lóbulo inferior derecho. No se observa focos de condensación ni nódulos de carácter sospechoso. Pequeñas imágenes nodulares pulmonares subpleurales asociadas a leve incurvación de estructuras vasculares adyacentes en el segmento basal posterior del lóbulo inferior derecho y en el lateral del lóbulo medio, de aspecto atelectásico. No se observa derrame pleural. Grandes vasos mediastínicos permeables y de calibre conservado. Placas de ateroma parcialmente calcificadas parietales aórticas. Corazón de tamaño normal. Extensas calcificaciones en arterias coronarias. No se observa derrame pericárdico. Tampoco se observaron adenopatías. Líquido laminar pleural derecho residual. Sin lesiones óseas de carácter agresivo. Pequeña lesión focal hepática hipodensa en el segmento II, inespecífica.

IMPRESIÓN:
Atelectasias y cambios de aspecto postquirúrgico basales derechos. Ateromatosis aortocoronaria.